Tomografía computada de tórax

Hallazgos:
Se obtiene adecuada opacificación de arteria pulmonar y ramas principales. Defecto de llene compatible con trombo en ramas para segmentos apical y posterior del lóbulo superior derecho, rama interlobar derecha y rama para los segmentos basales anterior, medial, posterior y lateral del lóbulo inferior derecho. A izquierda en la bifurcaron para los segmentos anterior y apicoposterior del lóbulo superior izquierdo, segmento lingular, y segmentos basales lateral anterior, medial y posterior del lóbulo inferior derecho. Diámetro de arteria pulmonar en la bifurcación 1,8 cm. Corazón de forma y tamaño normales. No se observa derrame pericardico. Relación VD:VI menor a 1. Traque y bronquios principales permeables, de calibre conservado. Pulmones bien insuflados. No se observa focos de condensación ni derrame pleural.

Impresión:
TEP para los segmentos descritos, sin signos evidentes de sobrecarga ventricular ni hipertensión pulmonar.